Hallazgos:
Árbol traqueo bronquial principal permeable. Pequeños traqueocele. Sin imágenes de condensación. Nódulo parcialmente calcificado de 6 mm en el segmento posterior del LSD. Superficies pleural y pericárdica sin alteraciones. No se observa derrame pleural. Corazón de tamaño normal. Grandes vasos mediastínicos de calibre y trayecto normales. Adenopatías mediastínicas paratraqueales, para y sub-aórticas, subcarinales y periesofágicas de hasta 12 mm. No se observa linfonodos hiliares aumentados de tamaño. Esqueleto torácico sin lesiones destructivas ni infiltrativas evidentes. Aparente engrosamiento de las paredes del tercio distal del esófago, asociado a imágenes sugerentes de várices esofágicas y circulación colateral periesofágica. Nódulo tiroideo derecho hipodenso.

Impresión diagnóstica:
No se observan signos de proceso infeccioso en el tórax. Engrosamiento parietal del esófago torácico distal en relación a la presencia de circulación colateral a este nivel. Adenopatías mediastínicas inespecíficas.